TOMOGRAFÍA COMPUTADA DE TÓRAX

Antecedentes clínicos de Ca gástrico, etapificación. No se dispone de TC de tórax para comparar. Hallazgos. Tráquea y bronquios de calibre normal, permeables. Pequeños nódulos no mayores de 5 mm subsólidos pulmonares bilaterales periféricos en los lóbulos superiores. Nódulo en vidrio esmerilado en segmento anterior del lóbulo superior derecho de 11 mm. No se en identifican áreas de condensación. No hay evidencias de derrame pleural. Corazón de tamaño y configuración normales. Arteria pulmonar de calibre normal. Aorta de calibre normal, con placas de ateroma parcialmente calcificadas en las paredes. No se identifica adenopatías en mediastino. Esófago - entero anastomosis, sin masas adyacentes, ascendida al tórax. Tiroides con nódulo de 14 mm izquierdo, con áreas quísticas y calcificaciones. No se identifica lesiones óseas destructivas. Cambios degenerativos y desviación dextroconvexa la columna dorsal. Múltiples fracturas por insuficiencia con acuñamiento anterior de cuerpos vertebrales dorsolumbares, con rasgo reciente en T9. Fracturas antiguas de arcos costales bilaterales.

IMPRESIÓN:
Pequeños nódulos pulmonares bilaterales, con nódulo en vidrio esmerilado dominante en lóbulo superior derecho, indeterminados. Se sugiere controlar. Nódulo tiroideo izquierdo. Ateromatosis aórtica. Acuñamientos vertebrales múltiples.